Descripción de hallazgos: Estudio limitado por artefacto de movimiento respiratorio e hipo insuflación. Adecuada opacificación de la arteria pulmonar y de sus ramas principales, no identificando defectos de llene en el árbol arterial pulmonar evaluable. Corazón de tamaño conservado. Calcificaciones extensas en vasos coronarios. Tronco de la arteria pulmonar de calibre normal. Dilatación de la aorta torácica ascendente, mide 42 mm. Placas parietales calcificadas en el arco aórtico, aorta descendente y troncos vasculares supraaórticos. Pericardio fino, sin derrame. No se observa derrame pleural significativo. No identifico linfonodos mediastínicos mayores de 10 mm. Linfonodos subcarinales calcificados. Vía aérea central principal permeable. Focos de condensación y áreas de relleno alveolar en el segmentos posterior del lóbulo superior derecho, lateral del lóbulo medio y en lóbulo inferior derecho. También se aprecia imagen de consolidación del lóbulo inferior izquierdo. Esqueleto torácico sin lesiones agresivas evidentes.
Impresión: Estudio limitado parcialmente, sin evidencia de tromboembolismo pulmonar. Focos de condensación bilaterales, de predominio en campo pulmonar pulmonar derecho, que pueden tener un origen inflamatorio infeccioso. Ateromatosis aórtica, de vasos coronarios y troncos supraaórticos.